TC de tórax

Hallazgos:
Árbol tráqueo-bronquial principal permeable. Grandes vasos mediastínicos de trayecto y calibre normal. Volúmenes pulmonares conservados. Nódulo sólido de 3 mm en el lóbulo superior derecho (imagen 51). Nódulo sólido de 2 mm en el lóbulo superior izquierdo (imagen 76). Nódulo sólido de 3 mm en el lóbulo inferior derecho (imagen 104). Dos nódulos con aspecto de linfonodos intrapulmonares, uno en el lóbulo superior derecho y otro en el lóbulo inferior izquierdo (imagen 88 y 94 respectivamente). No se observa derrame pleural. No se observa linfonodos mediastínicos aumentados de tamaño. Corazón de tamaño normal. Espondilosis dorsal.

Impresión:
Pequeños nódulos pulmonares de naturaleza indeterminada